Informe de TC de tórax

Hallazgos:
Tráquea y bronquios fuentes permeables. Secreciones traqueobronquiales Tubo endotraqueal a 5.7 cm de la carina. Grandes vasos mediastínicos de trayecto y calibre conservado con calcificaciones parietales a nivel del arco aórtico. Pulmones bien insuflados. En el examen actual ya no se observa el derrame pleural bilateral, existiendo reexpansión total del lóbulo inferior izquierdo y casi completa del lóbulo inferior derecho, con algunos fenómenos atelectásicos basales ipsi laterales. Pig tail in situ en ambas bases pulmonares. Han disminuido las opacidades centrolobulillares, observadas en el examen anterior en relación al segmento posterior del lóbulo superior derecho. Actualmente se observan algunas opacidades centrolobulillares de en el lóbulo inferior derecho y pequeña condensación periférica. No se observa linfonodos mediastínicos aumentados de tamaño. Corazón de tamaño normal. Catéter venoso central derecho en vena cava superior. Vía venosa subclavia izquierda con extremo distal en vena braquio cefálica. Catéter tipo Swan Ganz con extremo distal en arteria pulmonar derecha. Se ha retirado sonda enteral.

Impresión diagnóstica:
Regresión del derrame pleural bilateral en relación a tubos de drenaje bibasales y reexpansión pulmonar de ambas bases. Secreciones traqueobronquiales. Pequeña condensación subpleural basal derecha.